TC de tórax
Hallazgos: Árbol traqueo-bronquial principal permeable. Tenue opacidad en vidrio esmerilado bilateral, de predominio perihiliar, de similar cuantía que examen anterior. Persisten pequeños focos de relleno alveolar periféricos en LID. Moderado enfisema pulmonar de distribución centrolobulillar. Nódulo de 6 mm en segmento apicoposterior del LSI (imagen 84), inespecifico. Superficies pleurales y pericardio sin alteraciones. Corazón de tamaño normal. Grandes vasos mediastínicos de trayecto y calibre normales. Ateromatosis calcificada aortica y coronaria. No se observan linfonodos mediastínicos mayores de 10 mm. Linfonodo axilar izquierdo de 10 mm. Esqueleto torácico sin lesiones. Signos degenerativos de columna dorsal. Dos sondas enterales avanzadas a abdomen.
Impresión: Vidrio esmerilado bilateral sin cambios significativos respecto a examen anterior. Pequeños focos de relleno alveolar derechos, similar a estudio previo. Enfisema pulmonar moderado. Nódulo apical izquierdo sin cambios, inespecífico. Ateromatosis aortocoronaria.